TC DE TÓRAX
HALLAZGOS: Opacificación en rango límite de la arteria pulmonar y sus ramas. En estas condiciones, no se observan defectos de llene en el árbol arterial pulmonar compatibles con trombos. Tronco de la arteria pulmonar de 27 mm de diámetro. Cámaras cardiacas de tamaño conservado, con relación VD/VI < 1. Calcificaciones en los velos de la válvula aórtica. Grandes vasos mediastínicos sin alteraciones. Placas parietales en aorta, vasos supraaórticos y coronarios. No se observan linfonodos mediastínicos aumentados de tamaño. Superficies pleurales y pericardio sin alteraciones. Árbol traqueo-bronquial principal permeable. Extensos focos en vidrio esmerilado y de condensación panlobares, con algunas áreas con patrón de empedrado, de predominio periférico. Moderado enfisema pulmonar centroacinar. Esqueleto torácico sin lesiones. Disminución difusa de la densidad hepática, compatible con esteatosis. Densa calcificación adyacente a asa de colon transverso, inespecífica.
IMPRESIÓN: Examen sin evidencias de tromboembolismo pulmonar. Hallazgos descritos son altamente sugerentes de neumonía por covid-19. Enfisema pulmonar. Ateromatosis aortocoronaria y de vasos supraaórticos.